Tomografía computada de tórax

Hallazgos:
Tráquea y bronquios principales permeables. En el lóbulo superior derecho y adyacente al mediastino se identifica una masa pulmonar sólida, que amputa el bronquio y los vasos del lóbulo superior, mide aproximadamente 93 x 80 mm. Esta masa se extiende hasta el hilio pulmonar y determina compresión de la vena cava superior y del cayado de la vena ácigos. Se asocia a múltiples nódulos pulmonares y cisurales satélite y a otros nódulos pulmonares izquierdos de distribución al azar, el mayor de 8 mm (en número mayor a 10). Fino retículo subpleural bilateral. Moderado derrame pleural derecho, asociado a engrosamiento nodular de la pleura, especialmente en la región basal. No se identifica derrame pleural izquierdo ni pericárdico. Corazón de tamaño normal. Adenopatías paratraqueales superiores e inferiores derechas, subcarinales, periesofágicas, retrocrurales y en la cadena mamaria derecha de hasta 17 mm, algunas con centro hipodenso. Adenopatías retroperitoneales de hasta 15 mm. Esqueleto torácico sin lesiones traumáticas ni infiltrativas. Lesiones de aspecto quístico en lóbulo hepático izquierdo.

Impresión:
Masa pulmonar del lóbulo superior derecho, que impresiona corresponder a neoplasia primaria pulmonar, asociada a múltiples nódulos pulmonares bilaterales, adenopatías torácicas y abdominales y compresión de la vena cava superior. Engrosamiento pleural nodular y derrame pleural derecho moderado.